TOMOGRAFÍA COMPUTADA DE TÓRAX
HALLAZGOS: Examen técnicamente adecuado, con buena opacificación de la arteria pulmonar y sus ramas. No se observan defectos de llene en el árbol arterial pulmonar compatibles con trombos. Tronco de la arteria pulmonar de calibre aumentado mide 33 mm de diámetro. Cámaras cardiacas de tamaño conservado, con relación VD/VI < 1. Grandes vasos mediastínicos sin alteraciones. No se observan linfonodos mediastínicos aumentados de tamaño. Superficies pleurales sin alteraciones. Leve cantidad de líquido pericárdico. Árbol traqueo-bronquial principal permeable. Bronquiectasias bilaterales, mayor en los lóbulos inferiores, con fenómenos de impactación mucosa de la vía aérea distal. Pulmones adecuadamente insuflados, con múltiples opacidades nodulares bilaterales solidos y subsólidos, algunos con broncograma aéreo. Areas de atenuación en vidrio esmerilado en ambos pulmones, asociados a las lesiones nodulares Esqueleto torácico sin lesiones.
IMPRESIÓN: Examen sin evidencias de tromboembolismo pulmonar. Múltiples opacidades nodulares bilaterales de naturaleza indeterminada. Bronquiectasias bilaterales.